TOMOGRAFÍA COMPUTADA DE TÓRAX
DESCRIPCIÓN DE HALLAZGOS: Traquea y bronquios principales permeables y de calibre normal. En el parénquima pulmonar no se observan focos de condensación. Pequeño nódulo no mayor de 2 mm. en el segmento antero medial del lóbulo inferior izquierdo. Superficies pleurales normales. Grandes vasos de configuración y calibre conservado. Corazón de tamaño normal. En el mediastino se observan varios linfonodos, en mayor número que lo habitual, todos ellos menores de 10 mm. Adenopatías axilares bilaterales de hasta 1,7 cm. de diámetro.
IMPRESIÓN: Pequeño nódulo pulmonar izquierdo aislado en el lóbulo inferior izquierdo. Adenopatías axilares.